TC de tórax

Antecedentes clínicos:
Enfermedad pleuropulmonar relacionada al asbesto. Estenosis mitral. Prótesis valvular. Disnea.

Hallazgos:
Tráquea y bronquios permeables. Leve engrosamiento bronquial bilateral de predominio en los lóbulos inferiores. Opacidades lineales subpleurales bilaterales, mayores en el pulmón derecho. Derrame pleural basal izquierdo, tabicado hacia la región posterolateral, de similar cuantía que en el estudio anterior. Persisten las placas pleurales calcificadas bilaterales, sin cambios significativos. Aorta torácica y arteria pulmonar de calibre conservado. En el territorio vascular pulmonar no se observan trombos. Calcificaciones en arterias coronarias. Corazón aumentado de tamaño, sin variaciones. Prótesis valvular. Electrodos marcapasos con extremos en la aurícula y VD. No se observan adenopatías hiliares o mediastínicas. Estructura ósea sin lesiones destructivas o infiltrativas. Suturas metálicas normales con signos de la unión.

Impresión:
Hallazgos compatibles con enfermedad pleuroparenquimatosa por inhalación de asbesto. Derrame pleural izquierdo crónico, sin cambios significativos. Algunos signos de edema intersticial. Cardiomegalia. Prótesis valvular.